DESCRIPCIÓN DE HALLAZGOS:
Árbol traqueobronquial principal permeables. No se observan focos de condensación ni nódulos sospechosos. Superficies pleurales y pericardio sin alteraciones. Corazón de tamaño normal. Grandes vasos mediastínicos de trayecto y calibre normales. Ateromatosis calcificada de la aorta. No se observan adenopatías mediastínicas. No evidencia de lesiones óseas traumáticas ni destructivas en el esqueleto visualizado. Lesión hipovascular en el segmento 4 para de 11 mm. Lesión nodular sólida suprarenal derecha parcialmente calcificada inespecifica.

IMPRESIÓN:
Ateromatosis aórtica. Calcificación de suprarrenal derecha, de aspecto secuelar. Lesión hepática de aspecto quística.